INFORME DE TC DE TÓRAX

DESCRIPCIÓN DE HALLAZGOS:
Evaluación preoperatoria, enfermedad severa de tres vasos coronarios. Hallazgos. Vía aérea principal permeable. No se observa focos de condensación ni nódulos pulmonares de carácter sospechoso. Algunas opacidades en vidrio esmerilado peribroncovasculares en el lóbulo inferior derecho. Bandas atelectásicas bibasales. Grandes vasos mediastínicos de calibre normal. Calcificación parietal en el origen del tronco arterial braquiocefálico derecho, origen de arteria subclavia izquierda, raíz aórtica y aorta descendente, no se observa compromiso cálcico de la aorta ascendente tubular. Corazón de tamaño aumentado por dilatación del VI. Extensas calcificaciones en arterias coronarias. Imagen lineal subendocárdica hipodensa apical en el VI. No se observa derrame pericárdico. Tampoco se identificaron adenopatías. Superficie pleural lisa, sin derrame. La distancia mínima entre el pericardio y la tabla interna del esternón es de 9 mm medido a nivel del cuerpo distal. Sin lesiones óseas de carácter destructivo.

IMPRESIÓN:
Focos de vidrio esmerilado del lóbulo inferior derecho, que pueden ser de origen inflamatorio. Ateromatosis aortocoronaria. Dilatación ventricular izquierda y secuela infarto apical en VI.